TC de tórax
Descripción de hallazgos: Insuficiencia respiratoria aguda, sospecha de tromboembolismo pulmonar, se cuenta con tomografía computada tórax sin contraste del 8 de septiembre de 2019. Hallazgos. Adecuado contraste de la arteria pulmonar y sus ramas, no se observa defectos de llenado sugerentes de trombos. Tronco arterial pulmonar dilatado, mide 33 mm. Corazón de tamaño normal, con adecuada relación entre sus cámaras. Calcificaciones en el anillo mitral y en arterias coronarias, no se observa derrame pericárdico. Aorta torácica permeable y de calibre normal. Ha aparecido leve derrame pleural bilateral. Algunas de las masas pulmonares bilaterales han aumentado de tamaño, especialmente la del lóbulo inferior derecho y otras en el lóbulo superior izquierdo han confluido. Han aparecido focos de tenue vidrio esmerilado rodeando las masas en los lóbulos superiores y en los segmentos superiores de los lóbulos inferiores. Mayor engrosamiento septal liso pulmonar bilateral. Sin lesiones óseas de carácter destructivo. Nódulo hipodenso tiroideo derecho de 14 mm. El resto del estudio sin variaciones significativas que consignar.
Impresión diagnóstica: Sin evidencia tromboembolismo pulmonar. Leve derrame pleural bilateral. Aumento de tamaño de algunas masas pulmonares bilaterales. Aparición de vidrio esmerilado pulmonar bilateral, inespecífico, puede ser de origen inflamatorio, hemorrágico o estar en contexto de congestión pulmonar. Resto sin variaciones significativas.